DESCRIPCIÓN DE HALLAZGOS: Árbol tráqueo-bronquial principal permeable. Pulmones sin imágenes de condensación. Pequeños nódulos pulmonares menores a 4 mm en el segmento anterior del lóbulo superior derecho (imagen 61), lateral del lóbulo medio (imagen 73), en segmento basal posterior del LID (imagen 99) y dos en el segmento anterior del lóbulo superior izquierdo (imagen 49-50). Grandes vasos mediastínicos de trayecto y calibre normal. No se observa derrame pleural ni pericárdico. Calcificación pleural basal izquierda de 6 mm, inespecífica. No se observa linfonodos mediastínicos aumentados de tamaño. Corazón de tamaño normal. Esqueleto torácico sin evidencia de lesiones destructivas ni infiltrativas.
IMPRESIÓN: Pequeños nódulos pulmonares bilaterales, de naturaleza indeterminada.